Informe de TC de tórax
Hallazgos: Tubo traqueal en buena ubicación. Tráquea distal y bronquios principales permeables. Algunas secreciones traqueales. Cambios postquirúrgicos en mediastino anterior, con clips quirúrgicos en mediastino y signos de resección en cuña en lóbulo superior izquierdo y en segmento medial del lóbulo medio. Tubo de drenaje subxifoideo, con extremo distal en relación a la colección mediastínica, localizada anterior a los grandes vasos, la cual presenta algunas burbujas de gas y mide aproximadamente 63 x 27 mm en sus diámetros axiales principales, con una extensión cefalocaudal aproximadamente de 80 mm. Esta colección se extiende hacia la esternotomía en su aspecto más superior (posterior al cerclaje más craneal), donde se observa distracción del afrontamiento óseo, irregularidad de la superficie cortical y burbujas de gas. Ausencia de la vena innominada e irregularidad del aspecto superior de la vena cava superior, posiblemente post quirúrgico. Mínimo engrosamiento pericárdico y del tejido adiposo epipericárdico, posiblemente por contigüidad. Leve enfisema y cambios edematosos del celular subcutáneo de la pared torácica anterior a la esternotomía. Aorta torácica y de calibre normal. Tronco de la arteria pulmonar de 32 mm. Troncos arteriales supraaórticos permeables y de calibre conservado. No se identifican focos de condensación. Leve derrame pleural bilateral, a derecha con componente intracisural. Atelectasias lobar inferior derecha y subsegmentarias bilaterales, siendo significativamente mayores en el lóbulo inferior izquierdo, lóbulo medio y en ambos lóbulos superiores. Tubos de drenaje pleural derecho e izquierdo, con extremos distales en espacio pleural apical bilateral. No se identifican nódulos pulmonares de aspecto sospechoso mayores de 5 mm. Corazón de tamaño normal. Pequeñas adenopatías prevasculares de hasta 8 mm. No se observan otros linfonodos mediastínicos mayores 10 mm. No se identifican otras lesiones de aspecto agresivo en esqueleto torácico. Sonda enteral cursando por esófago, con extremo distal infradiafragmático.
Impresión: Cambios postquirúrgicos en mediastino anterior y en parénquima pulmonar, identificando una colección mediastínica anterior con burbujas de gas y signos de dehiscencia de la esternotomía en su región más craneal. Leve derrame pleural bilateral con atelectasia lobar inferior derecha y subsegmentarias bilaterales. Dilatación del tronco de la arteria pulmonar.